TC de tórax
Descripción de hallazgos: Árbol tráqueo-bronquial principal permeable. Grandes vasos mediastínicos de trayecto y calibre normal, permeables. Derrame pleural derecho de moderada cuantía, loculado asociado a realce de la pleural parietal y burbujas de gas en su espesor. Derrame pleural izquierdo de escasa cuantia, también loculado. Neumotórax laminar bilateral. Presencia de liquido en el mediastino anterior, asociado a burbujas aéreas en su interior y hacia superior espontáneamente mas denso sin el contraste. Leve derrame pericardico. Condensaciones atelectásicas bibasales. Calcificaciones parietales aórticas y de arterias coronarias. Püentes aorto coronarios y de la mamaria interna izquierda. Crecimiento ventricular izquierdo.
Impresión: Imagen compatible con empiema pleural bilateral y mediastinitis anterior.